Descripción de hallazgos:
Respecto al control previo se observa actualmente la pared esofágica de grosor prácticamente normal, con una leve dilatación del lumen esofágico. No se observa engrosamientos focalizados de la pared. El tejido adiposo mediastínico en particular el periesofágico es de densidad tomográfica normal. Persisten múltiples linfonodos levemente aumentados de tamaño en ventana aorto-pulmonar y paratraqueales inferiores y un linfonodo con calcificación “en cáscara de huevo” en el hilio pulmonar derecho. No se observa derrame pleural ni pericárdico. Parénquima pulmonar de evaluación limitada por artefacto de movimiento respiratorio. No se demuestra nódulos ni masas pulmonares. Vía venosa central subclavia izquierda con extremo distal en vena cava superior. No observo neumotórax.

Impresión:
Control evolutivo satisfactorio de hematoma esofágico.